TOMOGRAFÍA COMPUTADA DE TÓRAX
HALLAZGOS: Pulmones marcadamente hipo insufladoslo que limita la valoración del parénquima pulmonar. Árbol traqueo-bronquial permeable. Bronquiectasias cilíndricas en segmentos basales posteriores de ambos lóbulos y segmento medial del lóbulo medio. Opacidad reticular apicoposterior izquierda. Nódulo sólido en el segmento medial del lóbulo medio, de 23 mm de diámetro (imagen 195). Dos nódulos sólidos en el segmento apical del lóbulo superior derecho (imagen 109) y segmento superior de la língula, de 5 y 7 mm respectivamente. Escasas opacidades centrolobulillares , con algunas imágenes de árbol en brote más marcado en lóbulo medio, língula y segmentos basales de lóbulos posteriores. Fino patrón reticular subpleural en segmentos posteriores de ambos lóbulos inferiores, posiblemente hipoventilatorio. Atelectasias subsegmentarias en el segmento basal posterior del lóbulo inferior derecho y basal lateral del lóbulo inferior izquierdo. Superficies pleurales y pericardio sin alteraciones. Corazón de tamaño normal. Ateromatosis cálcica del arco aórtico y aorta descendente. Grandes vasos mediastínicos de trayecto y calibre normales. Adenopatías cervicales inferiores de hasta 11 mm de eje menor. Adenopatías hiliares derechas de hasta 12 mm. Adenopatía subcarinal de 12 mm. Pequeña hernia hiatal. Espondilosis dorsal.
IMPRESIÓN: Examen limitado por hipo insuflación. Nódulo pulmonar del lóbulo medio, por su tamaño es sospechoso de lesión neoplásica. Nódulos pulmonares en lóbulo superior derecho y língula, de naturaleza indeterminada. Escasas opacidades dispersas sugerentes de bronquiolitis.